TC de tórax

Hallazgos:
Traquea con secreciones. Bronquios principales permeables. Grandes vasos mediastínicos de trayecto y calibre normal. Calcificaciones parietales en aorta toráxica. Ha disminuido el foco de condensación en el lóbulo inferior derecho. El foco de condensación del lóbulo inferior izquierdo ha aumentado discretamente. En ambos se ha hecho patente un patrón de tipo perilobulillar. No se observa derrame pleural. No se observa linfonodos mediastínicos aumentados de tamaño. Corazón de tamaño normal. Calcificación alargada por debajo de la clavícula izquierda. Glándula tiroides aumentada de tamaño.

Impresión:
Focos de condensación en ambos lóbulos inferiores, con patrón perilobulillar ¿neumonia organizada? Calcificación heterotópica infraclavicular izquierda. Bocio.